Informe de TC de tórax

Descripción de hallazgos:
Tráquea y bronquios principales permeables. Leve enfisema paraseptal y centrolobulillar superior bilateral. Opacidades centrolobulillares en vidrio esmerilado, de bordes mal definidos, asociadas a aisladas formaciones quísticas de pared levemente engrosada. No se identifica condensación. Superficies pleurales lisas. Corazón de tamaño normal. Pericardio sin alteraciones. La aorta ascendente mide 41 mm. El tronco de la arteria pulmonar mide 24 mm. No se observan linfonodos mediastínicos mayores a 10 mm. No se identifican lesiones óseas destructivas.

Impresión:
Enfisema pulmonar. Hallazgos compatibles con bronquiolitis respiratoria Aorta ascendente aumentada de calibre y aterosclerosis.